DESCRIPCIÓN DE HALLAZGOS: Árbol traqueo-bronquial principal permeable. No se observa focos de condensación. Retículo fino periférico asociado a algunas bronquiolectasias por tracción en el pulmón derecho, se acompaña de algunos focos a engrosamiento pleuroparenquimatoso. No se observa panal. Nódulo de 5 mm en segmento basal posterior de LID (Imagen 169). Derrame pleural laminar izquierdo. Corazón globalmente aumentado de tamaño. Pericardio sin alteraciones. Tronco de la arteria pulmonar de calibre normal, mide 29 mm, sin embargo, hay aumento de calibre y tortuosidad de sus ramas hasta la periferia, lo que puede reflejar hipertensión del territorio pulmonar. Ateromatosis aórtica y de vasos supraaórticos. No se observa linfonodos mediastínicos aumentados de tamaño. Esqueleto torácico sin lesiones traumáticas ni destructivas evidentes. En las porciones visibles del abdomen, se observa hígado disminuido de tamaño, con prominencia del lóbulo caudado, contornos nodulares y presencia de colaterales venosas, várices adyacentes a la unión esofagogástrica, además de leve a moderada cantidad de líquido libre abdominal. Engrosamiento de plano cutáneo de la región mamaria derecha.
IMPRESIÓN: Cambios actínicos pulmonares derechos. Nódulo pulmonar del lóbulo inferior derecho, de naturaleza, indeterminada. Cardiomegalia leve. Ateromatosis aórtica. Daño hepático crónico, con signos de hipertensión portal.